Hallazgos:
Árbol tráqueo-bronquial principal permeable. Focos de condensación ni áreas de vidrio esmerilado bilaterales, parcheados, de predominio periférico y basal, con algunas atelectasias subsegmentaria basales. Relleno alveolar perilobulillar en ambos pulmones. Moderado enfisema centrilobulillar. No se observan nódulos sospechosos. Superficies pleurales y pericardio sin alteraciones. No se observa derrame pleural. Corazón de tamaño normal. Grandes vasos mediastínicos de trayecto y calibre normal. Tronco arteria pulmonar de calibre normal, mide 25 mm. Ateromatosis aórtica y de ambas carótidas comunes. Adenopatías subaórticas y subcarinal de hasta 12 mm. No se observan lesiones traumáticas ni destructivas del esqueleto torácico. Espondilosis dorsal.

Impresión diagnóstica:
Compromiso parenquimatoso pulmonar bilateral multifocal sugerente de neumopatía COVID-19, con algunos signos de neumonía en organización. Moderado enfisema pulmonar. Adenopatías subaórtica y subcarinal, inespecíficas. Ateromatosis aórtica y de ambas carótidas comunes.